Informe de TC de tórax

Hallazgos:
Aorta torácica de calibre y trayecto conservados. Tronco de la arteria pulmonar de 31 mm de diámetro. Como variante anatómica se identifica una doble vena cava superior, desembocando la cava izquierda directamente en el seno coronario. Resto de los grandes vasos mediastínicos sin alteraciones. Cardiomegalia. No se observa derrame pericárdico. Imagen nodular de 12 mm a 43 mm de la carina, sugerente de secreción bronquial. Resto del árbol traqueo-bronquial principal permeable. No se observan linfonodos mediastínicos aumentados de tamaño. Pulmones adecuadamente insuflados, sin imágenes de condensación ni nódulos mayores a 3 mm. No se observa derrame pleural. Esqueleto torácico sin lesiones. Incidentalmente se identifica nefrolitiasis derecha no obstructiva de 4 mm y esteatosis hepática.

Impresión:
Examen sin evidencias de disección aórtica. Dilatación del tronco de la arteria pulmonar. Cardiomegalia. Nefrolitiasis derecha no obstructiva. Esteatosis hepática.